TC de tórax
Descripción de hallazgos: Árbol traqueo bronquial principal permeable. Nódulos sólidos pulmonares bilaterales, el mayor de 7 mm, subpleural en segmento basal lateral del lóbulo inferior derecho, sin cambios en número ni tamaño con respecto a examen previo. No se observa focos de condensación. Grandes vasos mediastínicos de trayecto y calibre normales. Engrosamiento pleural basal izquierdo, con imagen denso que impresiona corresponder a material quirúrgico, sin variaciones. No se observa derrame pleural ni neumotórax. Linfonodos mediastínicos de tamaño normal. Corazón de tamaño normal. No se observa derrame pericárdico. Signos de mastectomía izquierda. Esqueleto torácico sin lesiones destructivas.
Impresión: Control de nódulos pulmonares bilaterales, sin cambios significativos con respecto a estudio previo.